Informe de TC de tórax

Hallazgos:
Traquea permeable, con tubo endotraqueal a 4.8 cm de la carina. Grandes vasos mediastínicos de trayecto y calibre normal. Extenso derrame pleural derecho asociado a atelectasia pasiva de los segmentos basales del lóbulo inferior. Bandas atelectásicas en la base pulmonar izquierda. Derrame pleural izquierdo laminar. Linfonodos mediastínicos paratraqueales bilaterales, prevasculares y aortopulmonares aumentados de tamaño, hasta 13 mm. Linfonodos paratraqueales derechos calcificados. Corazón aumentado de tamaño. Ateromatosis cálcica de la aorta y arterias coronarias. Sonda enteral visible hasta estómago en este examen. Aumento de partes blandas a nivel preesternal, de aspecto postquirúrgico.

Impresión:
Derrame pleural masivo derecho asociado a atelectasia pasiva. Adenopatías mediastínicas.